Descripción de hallazgos: Artefacto por movimiento respiratorio y cardíaco. Buena opacificación de la arteria pulmonar y sus ramas. No se observa defectos de llene en el árbol arterial pulmonar compatibles con trombos. Tronco de la arteria pulmonar mide 27 mm de diámetro. Cámaras cardíacas de tamaño conservado, con relación VD/VI menor a 1. No se observa derrame pericárdico. Restantes vasos mediastínicos sin alteraciones. Adenopatías mediastínicas paratraqueales inferiores derechas e izquierdas de hasta 12 mm. Moderado derrame pleural bilateral, mayor a derecha. Árbol tráqueo-bronquial principal permeable. Extensos focos de condensación asociados a vidrio esmerilado que compromete el lóbulo superior derecho y parcialmente lóbulo inferior. También se observa otros pequeños focos de condensación en segmento apicoposterior de lóbulo superior izquierdo y segmento apical del lóbulo inferior izquierdo. Engrosamiento del intersticio axial y septal. Atelectasias bibasales. Marcado acuñamiento del cuerpo vertebral T6, con fusión con el cuerpo superior y deformidad de elementos vertebrales laterales y posteriores, asociado a cambios de aspecto postquirúrgico en las partes blandas adyacentes, de aspecto secuelar.
Impresión: Examen sin evidencia de tromboembolismo pulmonar. Neumonía bilateral, mayor a derecha. Moderado derrame pleural bilateral, mayor a derecha. Adenopatías mediastínicas.